Descripción de hallazgos:
Árbol traqueo-bronquial principal permeable con engrosamiento bronquial difuso y bronquiectasias y bronquiolectasias asociado a bronquiectasias varicosas en el segmento superior del lóbulo inferior izquierdo. No se observa panalización. Opacidades en vidrio esmerilado bilaterales con algunas discretas pequeños focos de condensación peribroncovasculares y algunos nodulillos con disposición en árbol en brote de predominio en ambas bases, mas acentuado a derecha. No se identifican nódulos mayores de 6 mm. Superficies pleurales y pericardio sin alteraciones. Corazón de tamaño normal. Grandes vasos mediastínicos de trayecto y calibre normales. Ateromatosis aórtica, vasos supraaórticos y arterias coronarias. No se observan linfonodos mediastínicos aumentados de tamaño. Esqueleto torácico sin lesiones. Espondilosis dorsal. Pequeña hernia hiatal.

Impresión diagnóstica:
Enfermedad pulmonar intersticial con elementos de fibrosis. Opacidades en vidrio esmerilado con algunos pequeños focos de condensación peribroncovasculares bilaterales, sugerente de proceso inflamatorio infeccioso en evolución. Ateromatosis aortocoronaria. Pequeña hernia hiatal.